Informe de TC de tórax

Hallazgos:
Pulmones poco insuflados, con disminución de volumen pulmonar mayor a izquierda. En estas condiciones se observa árbol traqueo-bronquial principal permeable. Opacidades lineales reticulares de predominio basal posterior mayores a derecha con panalización y bronquiolectasias por tracción. Además se observa imagen de condensación perihiliar derecha de predominio del lóbulo medio e inferior, con zonas en vidrio esmerilado y engrosamiento peribroncovascular. Superficies pleurales y pericardio sin alteraciones. Corazón de tamaño aumentado, con ateromatosis de arterias coronarias. Grandes vasos mediastínicos de trayecto normales. Aumento del diámetro del tronco la arteria pulmonar, mide 32 mm. Placas de ateroma calcificado aórticas. Adenopatías mediastínicas pretraqueales, subcarinales e hiliares derechas de hasta 13 mm Espondilosis multisegmentaria.

Impresión:
Condensación perihiliar derecha, asociado a engrosamiento peribroncovascular y zonas de vidrio esmerilado sugerentes de proceso inflamatorio infeccioso en evolucion.. Signos de enfermedad pulmonar intersticial difusa algo mayor a lo visualizado en estudio previo. Se sugiere controlar una vez resuelto el cuadro agudo. Adenopatías mediastínicas. Signos de hipertensión pulmonar. Ateromatosis de la aorta y arterias coronarias.